Hallazgos: Defectos de llene compatibles con trombos a nivel del segmento lateral del lóbulo medio y del segmento basal anterior del lóbulo inferior derecho. Arteria pulmonar a nivel de la bifurcación de calibre aumentado, mide 33mm. Corazón globalmente aumentado de tamaño, con trombos en apicales en ambos ventrículos. La relación VD/VI menor a 1. Dudosa imagen de trombo en la vena yugular derecha. Vía aérea principal permeable. Engrosamiento bilateral de las paredes bronquiales. Persisten los focos de condensación en segmento anterior del lóbulo superior derecho, lateral del lóbulo medio y gran parte del lóbulo inferior derecho, actualmente con aumento de las zonas hiperlúcidas centrales, sin variaciones significativas de la extensión del compromiso. Nódulo sólido de 10 mm en el segmento apical del lóbulo superior derecho y nódulos de 3 mm en el segmento superior del lóbulo inferior izquierdo, sin cambios. Atelectasias subsegmentarias basales izquierdas. Enfisema pulmonar leve. Ha disminuido considerablemente el derrame pleural derecho, actualmente laminar, con tubo de drenaje pleural. No se observa derrame pleural a izquierda. Leve derrame pericárdico. Linfonodos mediastínicos e hiliares derechos levemente aumentado de tamaño.
Impresión: Tromboembolismo pulmonar en ramas segmentarias del lóbulo medio y lóbulo inferior derecho. Focos de condensación derechos estables en extensión, compatibles con infarto-hemorragia. Trombos en ambos ventrículos. Dudosa imagen de trombo en la vena yugular derecha. Nódulos pulmonares bilaterales de naturaleza indeterminada.